TC de tórax
Descripción de hallazgos: El árbol tráqueo bronquial principal se observa permeable. Leve derrame pleural bilateral, asociado a la presencia de patron en panal de abejas subpleural, con pequeñas bronquiectasias bibasales. No se identifican focos de condensacion. Ateromatosis cálcica aórtica. Corazón de tamaño normal. No observo linfonodos mediastínicos aumentados de tamaño.
Impresión: Compromiso pulmonar intersticial tipo UIP Examen negativo para neumonia Leve derrame pleural bilateral. Ateromatosis calcica aortica.